Informe de TC de tórax
Descripción de hallazgos: Árbol tráqueo-bronquial principal permeable. Grandes vasos mediastínicos de trayecto y calibre normal. Escasas placas ateromatosas calcificadas en las paredes aorticas. No se observa linfonodos mediastínicos aumentados de tamaño. No se observa nódulos pulmonares. En el segmento superior del lobulo inferior izquierdo, posterior a a la vena pulmonar inferior izquierda, se observa un foco de condensación redondeado, de aproximadamente 3 cm de diámetro, rodeado por un halo de atenuación en “vidrio esmerilado”. En este lóbulo se identifica otros tres focos de atenuación en vidrio esmerilado, en el segmento superior, segmento basal posterior y segmento basal lateral. . No se observa derrame pleural. Corazón de tamaño normal.
Impresión diagnóstica: Las opacidades focales pulmonares son inespecíficas. Pueden corresponder a un cuadro infeccioso multifocal. Se sugiere control precoz para ver evolución.